TC de tórax

Descripción de hallazgos:
Paciente con fractura y yeso en antebrazo derecho, lo que dificulta el posicionamiento y la visualización debiendo aumentar factores de exposición. Árbol tráqueo bronquial principal permeable. Atelectasias subsegmentarias en el lóbulo medio, en el segmento lingular inferior y en los segmentos basales de ambos lóbulos inferiores. Atelectasias parciales de los lóbulos inferiores. No se observa focos de condensación ni nódulos de aspecto sospechosos. Leve derrame pleural bilateral mayor a izquierda. Leve neumotórax bilateral. Pericardio fino. Corazón de tamaño normal. Algunas burbujas de gas en el mediastino anterior. Grandes vasos mediastínicos de trayecto y calibre conservados. No se observa linfonodos mediastínicos aumentados de tamaño. Fractura del cartílago de la unión condroesternal de primer arco derecho, a 7 mm del borde lateral derecho del manubrio esternal, con moderado desplazamiento hacia posterior de la porción costal de la fractura. Este mismo arco presenta una fractura no desplazada de su porción posterior. Fractura conminuta del segundo arco costal anterior derecho y fractura de su cartílago condroesternal, cabalgada. Fractura conminuta del tercer arco anterior costal derecho, cabalgada y fractura cabalgada de su cartílago condroesternal. Fractura cabalgada del cuarto arco costal anterior derecho. Fractura impactada del quinto arco costal anterior derecho, el que presenta además una pequeña fractura no desplazada de su cartílago. Fracturas no desplazadas de sexto y séptimo arcos costales anteriores derechos y de la cortical lateral del cuarto arco costal anterior izquierdo. Leve enfisema de partes blandas en los tercios superiores de la pared torácica, mayor a izquierda.

Impresión diagnóstica:
Fracturas costales bilaterales según lo descrito, a derecha con características de tórax volante. Leve neumotórax bilateral. Atelectasia parcial de lóbulos inferiores. Derrame pleural bilateral leve mayor a izquierda. Leve enfisema de partes blandas de la pared torácica y mínimo neumomediastino.